TC de tórax

Descripción de hallazgos:
Árbol traqueo-bronquial principal permeable. No se identifican focos de condensación. Pequeño nódulo de 3 mm en el segmento basal lateral del lóbulo inferior derecho (imagen 227) y otro nódulo de 7 mm en el segmento apical del lóbulo superior derecho (imagen 89). Moderado enfisema centrolobulillar de predominio en los lóbulos superiores. Área de atenuación en vidrio esmerilado en el segmento basal posterior del lóbulo inferior derecho mal definida, de aproximadamente 31 mm, que estaba presente en cortes inferiores del tórax en tomografía de abdomen de enero de 2018. Atelectasia en banda de aspecto crónico en el segmento medial del lóbulo medio. Superficies pleurales y pericardio sin alteraciones. Corazón de tamaño normal. Grandes vasos mediastínicos de trayecto y calibre normales. Ateromatosis parcialmente calcificada del arco aórtico. No se observa linfonodos mediastínicos aumentados de tamaño. Esqueleto torácico sin lesiones destructivas. Espondilosis dorsal multisegmentaria y múltiples nódulos de Schmörl. Aumento de tamaño de la glándula tiroides, con pequeños nódulos hipodensos bilaterales.

Impresión:
Área de atenuación en virio esmerilado del lóbulo inferior derecho persistente, que puede ser de origen neoplásico. Pequeños nódulos pulmonares derechos, de naturaleza indeterminada. Moderado enfisema pulmonar. Ateromatosis aórtica.